TC de tórax

Hallazgos:
Persiste hematoma parietal aórtico que se extiende desde la aorta ascendente, distal al origen de las arterias coronarias a la aorta abdominal, de discreto menor espesor, actualmente mide 3 mm en la aorta ascendente versus 5,6 mm en examen previo. Diámetro máximo de la aorta ascendente 43 mm. Aumento significativo de tamaño de una laguna de medio de contraste en la pared medial del arco aórtico, mide 10 mm de longitud por 7 mm de profundidad versus 7 x 5 mm en los mismos ejes en examen previo, en íntima relación con la pared lateral izquierda del esófago. Derrame pleural laminar izquierdo de menor cuantía. Dilatación de arterias bronquiales, mayor que en examen previo. Leve cantidad de líquido pericárdico. No se observa trombos en ramas principales de la arteria pulmonar. Corazón sin cambios. Vía aérea central permeable, con impactaciones mucosas de la vía aérea distal. Se ha resuelto un área de relleno alveolar del segmento posterior del lóbulo superior derecho. Nódulos centrolobulillares en vidrio esmerilado en los segmentos basal medial y basal posterior del lóbulo inferior derecho, así como en el lóbulo superior derecho. Resto sin cambios significativos.

Impresión:
Control de hematoma intramural aórtico tipo A de Standford, con aparición de úlcera penetrante en el arco, según lo descrito. Nódulos centrolobulillares pulmonares derechos, que pueden ser origen inflamatorio.